Informe de TC de tórax

Descripción de hallazgos:
Árbol tráqueo-bronquial principal permeable. No se observa imágenes de condensación. Leve enfisema pulmonar centrolobulillar bilateral. Clip metálico y cambios postquirúrgicos en el lóbulo superior izquierdo con atelectasia en banda hacia distal, de leve mayor tamaño. El nódulo en relación a la atelectasia previamente descrito se mantiene sin cambios de tamaño, midiendo 12 mm, aunque se ha desplazado levemente hacia lateral. Opacidad nodular en vidrio esmerilado de límites poco definidos en segmento posterior del lóbulo superior derecho, de 8 mm, sin cambios Escasos nódulos pulmonares bilaterales menores de 4 mm sin cambios. No se observa derrame pleural. Grandes vasos mediastínicos de trayecto y calibre normales. Corazón de tamaño normal. No se observa linfonodos mediastínicos aumentados de tamaño. Linfonodo hiliar izquierdo de 10 mm sin variaciones. Reservorio en pared torácica anterior izquierda con catéter subclavio con extremo en vena axilar izquierdo.

Impresión diagnóstica:
Cambios postquirúrgicos en lóbulo superior izquierdo con leve aumento de atelectasia en banda hacia distal y opacidad nodular asociada estable en tamaño. Opacidad pulmonar en vidrio esmerilado superior derecha y pequeños nódulos pulmonares bilaterales de naturaleza indeterminada, sin cambios. Enfisema pulmonar leve.